TC de tórax
Hallazgos: Árbol traqueo-bronquial principal permeable. No se observa imágenes de condensación ni nódulos sospechosos. Superficies pleurales y pericardio sin alteraciones. Corazón de tamaño normal. Grandes vasos mediastínicos de trayecto y calibre normales. No se observa linfonodos mediastínicos comentados de tamaño. Esqueleto torácico sin lesiones traumáticas ni destructivas Remanente nodular con densidad de tejido adiposo de 10 mm en el músculo subescapular izquierdo, sin cambios respecto a estudio previo. Nódulo tiroideo derecho hipodenso de 8 mm.
Impresión: Control lipoma subescapular izquierdo operado, con pequeño remanente, sin cambios. Nódulo tiroideo derecho.